TC de tórax
Hallazgos: Árbol tráqueo-bronquial principal permeable. Grandes vasos mediastínicos de trayecto y calibre normal. Placas de ateroma calcificadas en arco aórtico. Pulmones bien insuflados, sin sombras de condensación. Dos nódulos de 2mm en el segmento anterior del lobulo superior izquierdo. Nódulo de 2mm en el segmento posterior del lobulo superior derecho. Nódulo de 2mm en el segmento lateral del lobulo medio. Banda atelectásica subsegmentaria en el lóbulo superior derecho con áreas de calcificación. Bandas atelectasicas subsegmentarias bibasales. No se observa derrame pleural. No se observa linfonodos mediastínicos aumentados de tamaño. Corazón de tamaño normal. Nódulo tiroideo derecho de 17mm.
Impresión: Nódulos pulmonares de aspecto indeterminado. Banda atelectásica del lobulo superior derecho. Nódulo tiroídeo.